TC de tórax
Hallazgos: Árbol traqueo-bronquial principal permeable. Pulmones sin imágenes de condensación. Nódulo de 4 mm en el LSI, subpleural, sin cambios con respecto a estudio previo (imagen 41). No han aparecido nuevos nódulos. Superficies pleurales y pericardio sin alteraciones. Corazón de tamaño normal. Grandes vasos mediastínicos sin alteraciones. No se observan linfonodos mediastínicos mayores de 10 mm. La región de la unión esófago enteral está mal definida y gruesa, parcialmente evaluable. Esqueleto torácico sin lesiones traumáticas ni infiltrativas.
Impresión: Nódulo subpleural del LSI, estable.